Informe de TC de tórax
Descripción de hallazgos: Vía aérea central permeable. Elevación del hemidiafragma derecho. En el segmento apico posterior del lóbulo superior izquierdo persiste un nódulo de 4 mm, sin variación. En el segmento lingular superior persiste nódulo de 3 mm. En el segmento basal lateral del lóbulo inferior izquierdo un nódulo subpleural de 4 mm. En el segmento apical del lóbulo superior derecho persiste un nódulo de 3 mm. No han aparecido nuevos nódulos pulmonares ni signos de linfangitis. En el mediastino no se ve adenopatías ni masas. Corazón y vasos de calibre y trayecto normal. Calcificación ateromatosa de la aorta torácica. No observo lesiones óseas sospechosas.
Impresión: Estudio sin evidencias de diseminación de primario conocido. Pequeños nódulos pulmonares que han permanecido estables desde año 2011, lo que es sugerente de nódulos benignos. Elevación del hemidiafragma derecho.